Hallazgos: Tráquea y bronquios principales permeables, con algunas impactaciones mucosas de la vía aérea distal. Pulmones adecuadamente insuflados, Nódulo en vidrio esmerilado en el segmento superior de lóbulo inferior izquierdo de 8 mm (imagen 74 ) de diámetro mayor, sin cambios. No se identifica la opacidad en vidrio esmerilado en segmento medial de LM de pulmón derecho descrita previamente. Nódulo de 3 mm (imagen 59) en segmento apical de lóbulo superior derecho, estable. Nódulos de 6 mm de base pleural posterior izquierdo y de 4 mm con base pleural anterior derecho, de aspecto no agresivo. Pericardio sin alteraciones. Corazón de tamaño normal. No se observa derrame pleural ni neumotórax. Grandes vasos mediastínicos de trayecto y calibre normales. No se observa linfonodos mediastínicos aumentados de tamaño. Esqueleto torácico sin lesiones traumáticas ni infiltrativas evidentes.
Impresión: Nódulo en vidrio esmerilado en lóbulo inferior izquierdo, sin cambios. Pequeño nódulo de lóbulo superior derecho de naturaleza indeterminada, también sin cambios.